TC de tórax
Hallazgos: Examen técnicamente adecuado, con buena opacificación del tronco de la arteria pulmonar y sus ramas. No se observa defectos de llene compatibles con trombos. Tronco de la arteria pulmonar de 24 mm de diámetro. Cámaras cardiacas de tamaño conservado, con relación VD/VI menor a 1. Restantes vasos mediastínicos de calibre y trayecto conservado. No se observa linfonodos mediastínicos de tamaño aumentado. Superficies pleurales y pericardio sin alteraciones. Árbol tráqueo-bronquial principal permeable, con algunas secreciones en la tráquea. Engrosamiento difuso de las paredes bronquiales Severo enfisema paraseptal sustancial y centrolobulillar moderado, de predominio en ambos lóbulos superiores, el cual no presenta variaciones significativas respecto a estudio previo. No se observa focos de condensación ni nódulos sospechosos. Tenues densidades centrolobulillares en vidrio esmerilado en el lóbulo inferior izquierdo. Esqueleto torácico sin lesiones de carácter destructivo. Acuñamiento de cuerpos vertebrales dorsales séptimo y octavo.
Impresión diagnóstica: Examen sin evidencias de tromboembolismo pulmonar. Severo enfisema pulmonar. Acuñamientos vertebrales dorsales. Algunos signos inflamatorios bronquiales en el lóbulo inferior izquierdo..